Tomografía computada de tórax
Hallazgos: Árbol traqueo-bronquial principal permeable. Nódulo sólido hiperdenso, de aspecto calcificado, bordes netos, redondeado, de 2,8mm en lóbulo superior izquierdo (imagen 104). Nódulo sólido de de forma triangular, de 3,mm, subpleural en segmento anterior del lóbulo superior derecho (imagen 124). Opacidades lineales basales que corresponden atelectasias su segmentarios o bandas cicatriciales. Pericardio sin alteraciones. Las cavidades derechas son prominentes.. Aorta torácica de calibre conservado. Placas de ateroma en la pared aórtica de troncos supraaórticos. Arteria pulmonar de calibre normal, mide 24 mm. Ausencia de representación de las arterias para los segmentos basales del lóbulo inferior izquierdo. Las arterias del lóbulo medio de menor calibre que lo esperado. Linfonodos mediastínicos de tamaño normal. Esqueleto torácico sin lesiones de aspecto infiltrativo.
Impresión: Pequeño nódulo subpleural derecho inespecífico. Signos tromboembolismo pulmonar crónico de segmentos basales del lóbulo inferior izquierdo. Ateromatosis aórtica.